Informe de TC de tórax

Descripción de hallazgos:
Árbol traqueo bronquial principal permeable. No se observan imágenes de condensación. Bandas atelectásicas en língula. Pequeño nódulo en el LSD de 4 mm (imagen 87). Nódulo poligonal de 4 mm (imagen 162) en lóbulo medio, con aspecto de linfonodo pulmonar. Nódulos subpleurales de entre 5 y 6 mm, algunos calcificados, como por ejemplo en el segmento basal lateral del LID (imagen 142) y segmento basal lateral del LII (imagen 202), benignos. Trazas de enfisema centro lobulillar. Pequeño quiste pulmonar de 6 mm en segmento superior de língula, inespecífico. Superficies pleurales y pericardio sin alteraciones. Corazón de tamaño normal. Grandes vasos mediastínicos de calibres y trayectos conservados. Ateromatosis aórtica, troncos supra aórticos y porciones visibles aorta abdominal. Algunos linfonodos hiliares y mediastínicos calcificados, no se observan linfonodos aumentados de tamaño. Espondilosis multisegmentaria y patología degenerativa discal caracterizada por fenómenos de vacío. No se observan lesiones óseas destructivas.

Impresión:
Pequeño nódulo pulmonar derecho inespecífico. Ateromatosis aórtica.